TC de tórax

Hallazgos:
Vía aérea principal permeable. No se observa imágenes de condensación. Enfisema paraseptal y centrolobulillar bilateral. Nódulos subpleurales menores de 4 mm en segmentos apical del lóbulo superior derecho. Dos nódulos de 4 y 6 mm en segmento superior del lóbulo inferior derecho. No se observa derrame pleural ni neumotórax. Grandes vasos mediastínicos de trayecto y calibre normales. Placas de ateroma parcialmente calcificadas parietales aórticas. Corazón de tamaño normal. Linfonodo paratraqueal inferior izquierdo de 10 mm.

Impresión:
Enfisema pulmonar. Nódulos pulmonares de naturaleza indeterminada. Ateromatosis cálcica aórtica.